Informe de TC de tórax
Hallazgos: Examen parcialmente limitado por artefacto de movimiento. En estas condiciones, la aorta torácica presenta calibre conservado y trayecto elongado. Placas ateromatosas parcialmente calcificadas aórticas y de vasos supraaórticos. Placas de ateroma en las arterias coronarias. Medidas de la aorta: Segmento Medida (mm) Anillo valvular aórtico 21 Porción sinusal 36 Unión sino-tubular 32 Aorta ascendente proximal 34 Aorta ascendente distal 34 Arco aórtico transverso 33 Arco aórtico distal 33 Istmo 33 Descendente 30 Tronco de la arteria pulmonar de calibre normal, mide 27 mm de diámetro a nivel de la bifurcación. El resto de los grandes vasos mediastínicos presentan calibre y trayecto normales. Como variante anatómica, la arteria vertebral izquierda surge directamente del arco aórtico. Superficies pleurales y pericardio sin alteraciones. No se observa derrame pleural. Corazón de tamaño normal. Calcificaciones de vasos coronarios. No se observan linfonodos mediastínicos ni hiliares aumentados de tamaño. Árbol traqueo-bronquial principal permeable, con escasas secreciones traqueales que se movilizan con la tos. No se observan imágenes de condensación ni nódulos sospechosos. Granulomas calcificados de 4 mm en los segmentos posterior del lóbulo superior derecho y anterior del lóbulo superior izquierdo, benignos. Atelectasias subsegmentarias en el segmento basal anteromedial, língula y lóbulo medio. Esqueleto torácico sin lesiones de carácter agresivo. Espondilosis dorsal. Pequeña hernia hiatal por deslizamiento.
Impresión: Examen sin evidencia de aneurisma de la aorta torácica. Ateromatosis cálcica aorto-coronaria y de vasos supraaórticos. Pequeña hernia hiatal.